Tomografía computada de tórax
Hallazgos: Árbol traqueo-bronquial principal permeable. Han aparecido nódulos pulmonares derechos de base pleural, de hasta de 24 mm de diámetro mayor. Aumento de tamaño del nódulo adyacente al tercer arco costal izquierdo, mide hasta 30 mm y medía 20 mm, actualmente con destrucción de este arco costal. Persisten múltiples nódulos y masas pulmonares bilaterales, algunos de mayor tamaño a excepción de la masa del LM que mide 70 mm (medía 83 mm). No se observa derrame pleural. Superficies pericárdicas sin alteraciones. Corazón de tamaño normal. Grandes vasos mediastínicos de calibre y trayecto normal. Adenopatías mediastínicas paratraqueal y paracardíacas derechas, de mayor tamaño respecto a examen previo, la mayor paratraqueal inferior derecha mide 20 x 41 mm (medía de 19 x 29 mm). Ha aparecido un linfonodo hiliar derecho de 11 mm.
Impresión diagnóstica: Masas y nódulos pulmonares con características de implantes secundarios, de mayor número y tamaño que en estudio previo, con compromiso lítico del tercer arco costal izquierdo. Adenopatías mediastínicas e hiliares derechas.